INFORME DE TC DE TÓRAX

DESCRIPCIÓN DE HALLAZGOS:
Examen técnicamente adecuado, con buena opacificación de la arteria pulmonar y sus ramas. Defecto de llene compatibles con trombosis en rama arterial para el segmento basal lateral del lóbulo inferior derecho.. Tronco de la arteria pulmonar de 23 mm de diámetro. Cámaras cardiacas de tamaño conservado, con relación VD/VI < 1. Grandes vasos mediastínicos sin alteraciones. Placas parietales calcificadas en aorta y vasos coronarios. Stent en arteria ascendente anterior. No se observan linfonodos mediastínicos aumentados de tamaño. Superficies pleurales y pericardio sin alteraciones. Árbol traqueo-bronquial principal permeable. Pulmones adecuadamente insuflados, sin imágenes de condensación ni nódulos. Enfisema paraseptal bilateral leve. Atelectasia subsegmentaria basal izquierda. Esqueleto torácico sin lesiones. Incidentalmente se identifica un nódulo suprarrenal derecho, indeterminado.

IMPRESIÓN:
Tromboembolismo pulmonar en rama arterial para segmento basal lateral del lóbulo inferior derecho, sin signos de sobrecarga del ventrículo derecho. Enfisema paraseptal . Ateromatosis aortocoronaria. Nódulo suprarrenal derecho, indeterminado.